Hallazgos: Los pequeños nódulos pulmonares de 2 y 3 mm ubicados en el pulmón derecho e izquierdo respectivamente, no presentan cambios al comparar con estudio anterior. No han aparecido otros nódulos. Superficies pleurales normales. Grandes vasos de configuración y calibre conservado. Corazón de tamaño normal. Linfonodos mediastínicos sin variación.
Impresión diagnóstica: Pequeños nódulos pulmonares sin cambios con respecto a examen anterior.